TC DE TÓRAX

HALLAZGOS:
Vía aérea principal permeable, con escasas secreciones en la carina. Bronquios de paredes de grosor normal. No se observa focos de condensación ni nódulos pulmonares sospechosos. No se observa derrame pleural. Grandes vasos mediastínicos permeables y de calibre conservado. Arteria pulmonar izquierda prominente. Corazón de tamaño conservado. Linfonodos mediastínicos de hasta 15 mm en el eje menor en la región subcarinal. No se observa adenopatías hiliares ni axilares. Esqueleto torácico sin lesiones destructivas.

IMPRESIÓN:
Linfonodos subcarinales levemente aumentados de tamaño. Resto del examen sin hallazgos significativos.